Hallazgos:
Artefacto de movimiento respiratorio que limitan la calidad estudio sin embargo con buena opacificación de la arteria pulmonar y sus ramas principales. No se observan defectos de llene en el árbol arterial compatibles con tromboembolismo. Tronco de la arteria pulmonar de 31 mm de diámetro. Cámaras cardiacas izquierdas aumentadas de tamaño, relación VD/VI < 1. VI dilatado de 60 mm. Aurícula izquierda de mayor tamaño de 36 cm². Pericardio sin alteraciones. Ateromatosis aortocoronaria, sin variación. No se han agregado adenopatías mediastínica. Derrame pleural moderado a derecha y leve a izquierda, de menor cuantía. Discreto engrosamiento pleural izquierdo difuso sin variación. Persiste importante engrosamiento del intersticio peribroncovascular y periférico de carácter congestivo. Enfisema paraseptal y centrolobulillar, con múltiples quiste enfisematoso bilaterales, sin cambios. Probable enfermedad pulmonar difusa con discretos elementos de fibrosis asociada, sin variación. Granulomas calcificados pulmonar en ambos lóbulos superiores. No se han agregado lesiones nodulares pulmonares ni áreas de condensación. Vía aérea permeable. No se han agregado lesiones óseas destructivas.

Impresión:
Estudio negativo para tromboembolismo pulmonar. Persisten signos de edema pulmonar, con diminución del derrame pleural bilateral respecto del control previo. Resto sin variación.